Tomografía computada de tórax

Descripción de hallazgos:
Árbol traqueo-bronquial principal permeable. Tenue patrón en vidrio esmerilado, asociado a algunos engrosamientos septales interlobulillares, en ambas bases pulmonares. Pequeño nódulo de 4 mm en el segmento superior del lóbulo inferior izquierdo (imagen 73). Derrame pleural bilateral, mayor a derecha, asociado a atelectasias subsegmentarias pasivas. Corazón de tamaño normal. Ateromas calcificados de ambas arterias coronarias. Aorta ascendente dilatada mide hasta 52 mm en región tubular. Placas ateromatosas calcificadas de pared aórtica. Placa de ateroma del cayado aórtico con un pequeño trombo adherido, este último de 8 mm. Defectos de llene el territorio vascular pulmonar de distribución segmentaria, bilateral. Leve dilatación del tronco de la arteria pulmonar mide 31 mm. Dilatación de arterias bronquiales. Se observan algunos linfonodos de hasta 6 mm, paratraqueales inferiores derechos y para aórticos. Lesión osteolítica de bordes bien definidos, en la cabeza humeral derecha, de aspecto no agresivo.

Impresión:
Hallazgos compatibles con tromboembolismo pulmonar sin signos de sobrecarga ventricular derecha. Derrame pleural bilateral mayor a derecha asociado a atelectasias subsegmentarias. Pequeño nódulo pulmonar del LII, de naturaleza indeterminada. Aneurisma de aorta ascendente. Pequeño trombo en el cayado aórtico Leve dilatación del tronco de la arteria pulmonar, que puede estar en contexto de hipertensión pulmonar.